Descripción de hallazgos:
Tráquea y bronquios permeables. Neumotórax laminar derecho. Tubo de drenaje pleural derecho con extremo en tercio superior del hemotórax, bien posicionado. Parénquima pulmonar de estructura normal, sin focos de condensación, bulas o blebs. Fenómenos atelectásicos basales bilaterales, mayor a derecha. Grandes vasos mediastínicos de trayecto y calibre normal. Corazón de tamaño normal. Pericardio sin alteraciones. Linfonodos hiliares y mediastínicos de tamaño normal. Leve enfisema de las partes blandas de la pared torácica derecha.

Impresión diagnóstica:
Neumotórax marginal derecho. Fenómenos atelectásicos basales bilaterales. Escaso enfisema de las partes blandas de la pared torácica derecha.